TC de tórax
Hallazgos: En estas condiciones, la tráquea y bronquios principales se idenfican permeables. Áreas de panalización subpleurales periféricas de predominio bibasal, asociado a bronquiectasias y bronquioloectasias por tracción, sin cambios significativos. También se identifican algunas áreas de atrapamiento aéreo que aumentan en cortes espirativos, dando un patrón de atenuación en mosaico en el parénquima pulmonar, de predominio en ambas bases. No se observan imágenes de condensación ni nódulos sospechosos. Corazón aumentado de tamaño. Pericardio sin alteraciones. Aumento de calibre de la arteria pulonar, mide 38 mm. (medía 34 mm). Restantes grandes vasos mediastínicos sin variaciones. Ateromatosis aorto coronaria. No se observa derrame pleural. No se observan linfonodos mediastínicos mayores de 10 mm. Artrodesis vertebral de T11 y T12 con tornillos y barras, con vertebroplastía de T11. Fractura por aplastamiento de L1. Secuela de fractura del tercio medio del esternón. HALLAZGOS Enfermedad pulmonar difusa con fibrosis, consistente con UIP, sin cambios significativos. Aumento de diámetro de la arteria pulmonar de mayor magnitud, puede estar en contexto de hipertensión pulmonar. Enfermedad de la via aérea pequeña. Cardiomegalia. Ateromatosis aorto coronaria.